DESCRIPCIÓN DE HALLAZGOS:
Se obtuvo buena representación del tronco de la arteria pulmonar y sus ramas, las que no presentan defectos de llenado sugerentes de trombos hasta las ramas subsegmentarias. El diámetro del tronco de la arteria pulmonar de 2,4 cm. Corazón de tamaño normal, con relación VD/VI menor a 1. No se observa derrame pericárdico ni derrame pleural. No hay signos de neumotórax. Pequeñas bandas atelectásicas subsegmentarias bibasales. El calibre de las arterias bronquiales se encuentra dentro de lo normal. Engrosamiento parietal concéntrico esofágico distal asociado a una adenopatía de 21 mm del ligamento gastrohepático. Nódulo redondo suprarrenal derecho de 17 mm y 17UH. Nódulo tiroídeo derecho de 15 mm, con algunas calcificaciones.

IMPRESIÓN DIAGNÓSTICA:
Examen negativo para TEP. Pequeñas bandas atelectásicas subsegmentarias bibasales. Engrosamiento parietal esofágico distal y adenopatía del ligamento gastrohepático. Nódulo redondo suprarrenal derecho inespecífico. Nódulo tiroídeo derecho.